TOMOGRAFÍA COMPUTADA DE TÓRAX

HALLAZGOS:
Árbol traqueo bronquial principal permeable En el parénquima pulmonar se demuestra innumerables nódulos cuyos diámetros varían entre 1 y 3 mm, de distribución al azar, en ambos campos pulmonares. No observo áreas de consolidación. Hay un derrame pleural leve a derecha, con signos de engrosamiento nodular pleural. No observo derrame a izquierda. En el mediastino se demuestra adenopatías prevasculares y subcarinales, estas últimas de límites no bien definidos, también hay adenopatías en el hilio pulmonar izquierdo. No observo lesiones óseas. Corazón de tamaño normal. No observo derrame pericárdico. Adenopatías paracardiacas de hasta 7 mm.

IMPRESIÓN:
Múltiples nódulos pulmonares con aspecto de implantes secundarios. Adenopatías mediastínicas en este mismo contexto. Leve derrame pleural derecho.